Informe de TC de tórax

Hallazgos:
Aorta torácica de calibre y trayecto conservados en todos sus segmentos. Ateromatosis cálcica aórtica y de vasos supra aórticos. Tronco de la arteria pulmonar de 26 mm de diámetro. No se observan defectos de llene en la arteria pulmonar y sus ramas compatibles con trombos. Catéter venoso subclavio derecho con extremo distal en aurícula derecha. Corazón de tamaño normal. Pericardio sin alteraciones. Linfonodos mediastínicos de tamaño normal. Leve derrame pleural bilateral y atelectasias pasivas bibasales. Árbol traqueo-bronquial principal permeable. Pulmones adecuadamente insuflados, sin nódulos. Esqueleto torácico sin lesiones.

Impresión:
Ateromatosis cálcica aórtica. Leve derrame pleural bibasal.